Tomografía computada de tórax

Descripción de hallazgos:
Vía aérea principal permeable. No se observa imágenes de condensación. Persistencia de la opacidad nodular en vidrio esmerilado en el segmento apical del lóbulo superior izquierdo de 7 mm y que no ha variado en sus características ni en tamaño (imagen 52). El pequeño nódulo mal definido de 3 mm en el segmento medial del lóbulo medio tampoco muestra cambios. No han aparecido otros nódulos. Ya no se observa derrame pleural ni pericárdico significativo. Grosor del pericardio menor de 2 mm. Grandes vasos mediastínicos de calibre normal. Corazón de tamaño conservado. No se observa adenopatías mediastínicas ni hiliares. Esqueleto torácico sin lesiones infiltrativas ni destructivas evidentes. Cálculo calcificado en lumen vesicular.

Impresión:
Nódulos pulmonares estables (sin cambios respecto a tomografías previas desde 2011). Colelitiasis.